Tomografía computada de tórax
Descripción de hallazgos: Árbol traqueo bronquial principal permeable. Engrosamiento bronquial bilateral. No se observa focos de condensación. Nódulo de 11 mm en el LSD adyacente a la superficie mediastínica, de contornos bien delimitados. Enfisema pulmonar tenue paraseptal y centrolobulillar con una pequeña imagen quística en el segmento basal posterior del lóbulo inferior derecho, de 20 mm. de diámetro mayor. A izquierda se observa un nódulo calcificado de aspecto benigno de 2 mm. Vasos mediastínicos de trayecto y calibre normales. Placas ateromatosas cálcicas aórticas y coronarias. Obstrucción significativa de la arteria subclavia izquierda. Cámaras cardíacas de tamaño normal. No se observa derrame pleural ni pericárdico. Adenopatías mediastínicas prevasculares, paravertebrales derecha e izquierda, de hasta 12 mm. de diámetro menor. Pequeña hernia diafragmática posterior izquierda con contenido adiposo.
Impresión: Signos inflamatorios bronquiales. Enfisema pulmonar. Nódulo pulmonar derecho de naturaleza indeterminada. Pequeñas adenopatías mediastínicas inespecíficas. Obstrucción significativa proximal en la arteria subclavia izquierda.